Tomografía computada de tórax

Hallazgos:
Vía aérea principal permeable. No se observa imágenes de condensación. No se observa derrame pleural ni neumotórax. Grandes vasos mediastínicos de calibre normal. Corazón de tamaño normal. Linfonodos mediastínicos de tamaño normal. Como variante se observa no fusión del cuerpo esternal en su tercio distal. Hernia hiatal por deslizamiento, pequeña.

Impresión:
Examen sin evidencias de diseminación intratorácica de enfermedad de base. Hernia hiatal.